INFORME DE TC DE TÓRAX
HALLAZGOS: Examen técnicamente adecuado, con buena opacificación de la arteria pulmonar y sus ramas. Defecto de llene central, asociado a dilatación de la rama arterial segmentaria basal-posterior derecha, compatible con trombo. Tronco de la arteria pulmonar de 25 mm de diámetro. Cámaras cardíacas son de tamaño conservado, con relación VD/VI < 1. Grandes vasos mediastínicos de trayecto y calibre conservados. Superficies pleurales sin alteraciones, sin derrame. Corazón de tamaño normal, pericardio fino. Árbol traqueo-bronquial principal permeable. Pulmones adecuadamente e insuflados, sin imágenes de condensación ni nódulos de aspecto sospechosos. No se observa lesiones óseas traumáticas ni infiltrativas.
IMPRESIÓN: Tromboembolismo pulmonar agudo derecho, sin sobrecarga ventricular derecha. Se conserva con Doctor [NOMBRE], informándose diagnostico de tromboembolismo pulmonar.